TC de tórax
Hallazgos: Examen técnicamente adecuado, con buena opacificación de la arteria pulmonar y sus ramas. No se observa defectos de llene en el árbol arterial pulmonar compatibles con trombos. El tronco de la arteria pulmonar mide 27 mm. Cámaras cardíacas de tamaño conservado, con relación VD/ VI menor a 1. No se observa derrame pericárdico. Restantes vasos mediastínicos de trayecto y calibre normales. Catéteres centrales yugulares bilaterales, el derecho con extremo distal en vena cava superior y el izquierdo insinuado en aurícula derecha. Adenopatía paratraqueal superior derecha de 14 mm. Derrame pleural bilateral laminar. Árbol traqueo-bronquial principal permeable, con algunas secreciones en el bronquio fuente izquierdo. Tubo traqueal en posición baja, a 7 mm de la carina. Opacidades parcheadas en vidrio esmerilado en lóbulos superior derecho, medio e inferior derecho. Atelectasias bibasales, en el lóbulo medio y la língula. No se observa nódulos sospechosos. Esqueleto torácico sin lesiones traumáticas ni destructivas. Sonda enteral avanzada a estómago.
Impresión: Examen sin evidencia de tromboembolismo pulmonar. Opacidades parcheadas en vidrio esmerilado derecha que pueden ser de origen inflamatorio. Derrame pleural bilateral laminar. Adenopatía mediastínica, inespecífica.